Hallazgos: Examen técnicamente adecuado, con buena opacificación de la arteria pulmonar y sus ramas. No se observan defectos de llene en el árbol arterial pulmonar compatibles con trombos. Tronco de la arteria pulmonar de 20 mm de diámetro. Cámaras cardiacas de tamaño conservado, con relación VD/VI < 1. Ateromatosis aorto-coronaria y de vasos supraaórticos. Árbol traqueo-bronquial principal permeable. Adenopatía calcificada de 12 mm paratraqueal inferior derecha. No se observan otros linfonodos mediastínicos aumentados de tamaño. La masa sólida en el mediastino posterior en posición infracarinal, descrita en el examen previo, está discretamente de menor tamaño mide 9.4 x 4.8 cm en sus ejes transverso, anteroposterior respectivamente y presenta algunas burbujas aéreas en su interior. Se ha hecho más evidente una lesión nodular de similares características en relación a las estructuras bronco vasculares el segmento medial del lóbulo medio. Han aparecido focos de vidrio esmerilado en los segmentos anterior y apicoposterior del lóbulo superior izquierdo. Se ha instalado tubo de drenaje pleural derecho, el que ingresa por pared torácica lateral derecha y presenta su extremo distal en el segmento basal posterior del lóbulo inferior derecho, con importante disminución de extenso derrame pleural derecho y reexpansión pulmonar ipsilateral. Persiste derrame pleural bilateral, de mayor cuantía a izquierda, asociado a atelectasia pasiva izquierda. Ha aparecido naumotórax derecho. Persiste leve derrame pericárdico. Extenso enfisema de partes blandas que se extiende desde nivel cervical hasta la pared torácica lateral derecha. Catéter venoso central derecho con su extremo distal en vena cava superior. Sonda enteral con su extremo distal en fondo gástrico. Esqueleto torácico sin lesiones de aspecto agresivo.
Impresión: Examen sin evidencias de tromboembolismo pulmonar. Neumotórax derecho. Vidrio esmerilado en el lóbulo superior izquierdo, que pudiese estar en el contexto de un cuadro inflamatorio-infeccioso. Masa sólida de mediastino posterior de menor tamaño respecto al examen previo. Derrame pleural bilateral, de mayor cuantía a izquierda, asociado a atelectasia pasiva. Leve derrame pericárdico. Enfisema de partes blandas. Resto del estudio sin variaciones.